Descripción de hallazgos:
Árbol traqueo-bronquial principal permeable. Pequeño nódulo de 2 mm en el LM (imagen 71). Banda atelectásica en el LM. Superficies pleurales y pericardio sin alteraciones. No se observa derrame pleural ni neumotórax. Corazón de tamaño normal. Grandes vasos mediastínicos de trayecto y calibre normales. Placas de ateroma calcificadas en el arco aórtico. No se observa linfonodos mediastínicos aumentados de tamaño. Esqueleto torácico sin lesiones traumáticas ni infiltrativas evidentes. Nódulos tiroideos hipodensos bilaterales de hasta 6mm. Ascitis.

Impresión:
Pequeño nódulo pulmonar derecho de naturaleza indeterminada. Ateromatosis cálcica Nódulos tiroideos bilaterales.